Hallazgos:
Tráquea y bronquios permeables, de calibre normal. Parénquima pulmonar de estructura conservada, sin focos de condensación. Granuloma calcificado en la língula. No se observa derrame pleural. Grandes vasos de trayecto y calibre conservado. Prótesis valvular aórtica. Corazón de tamaño normal. Pericardio sin alteraciones. Linfonodos hiliares y mediastínicos de tamaño normal. Ateroesclerosis aórtica y de tronco supra aórtico. No se identifican adenopatías en las regiones cervicales inferiores o axilares. Estructura ósea de aspecto conservado. Suturas metálicas esternales.

Impresión:
Ateroesclerosis aórtica y de tronco supra aórtico. Granuloma calcificado en el lóbulo superior izquierdo.